Informe de TC de tórax
Descripción de hallazgos: Árbol traqueo-bronquial principal permeable. Opacidad lineal del lóbulo superior derecho de 5 mm sin cambios (imagen 161). No han aparecido nuevos nódulos pulmonares. No se observan imágenes de condensación. Opacidades reticulares bilaterales, de distribución cortical basal, asociado a bronquioectasias y bronquiolectasias por tracción, sin cambios. Superficies pleurales y pericardio sin alteraciones. Corazón de tamaño normal. Dispositivo de marcapasos en el tercio superior de la pared torácica izquierda, con extremos distales en aurícula y ventrículo derecho. Grandes vasos mediastínicos de trayecto y calibre normales. Ateromatosis cálcica aórtica a nivel del cayado aórtico, vasos supraaórticos y arterias coronarias No se observan linfonodos mediastínicos aumentados de tamaño. Esqueleto torácico sin lesiones traumáticas ni infiltrativas evidentes. Reservorio de quimioterapia en el tejido celular subcutaneo de la región pectoral derecha, con extremo distal en vena cava superior. Nódulos tiroideos izquierdos, sin cambios.
Impresión diagnóstica: Opacidad lineal del lóbulo superior derecho, estable. Diminutos nódulos pulmonares indeterminados, sin cambios. Enfermedad pulmonar difusa fibrosas con patrón de posible UIP, estable. Ateromatosis aórto-coronaria y de vasos supraaórticos. Nódulos tiroideos izquierdos, estables.